INFORME DE TC DE TÓRAX

HALLAZGOS:
Examen técnicamente adecuado, con buena opacificación de la arteria pulmonar y sus ramas. No se observan defectos de llene en el árbol arterial pulmonar compatibles con trombos. Tronco de la arteria pulmonar de 20 mm de diámetro. Cámaras cardiacas de tamaño conservado, con relación VD/VI < 1. Grandes vasos mediastínicos sin alteraciones. No se observan linfonodos mediastínicos aumentados de tamaño mayores de 10 mm, pero sí se encuentran prominentes. No se identifica derrame pleural. pericardio sin alteraciones. Árbol traqueo-bronquial principal permeable. Pulmones con opacidades parcheadas en vidrio esmerilado, bilaterales, de predominio periférico y en los lóbulos inferiores. Algunas de éstas son de forma redondeada. No se identifican nódulos pulmonares mayores de 5 mm de diámetro. Atelectasias lineales en el segmento lingular superior. Esqueleto torácico sin lesiones traumáticas ni destructivas evidentes.

IMPRESIÓN:
Examen sin evidencias de tromboembolismo pulmonar. Neumonía multifocal bilateral que compromete todo los lóbulos pulmonares altamente sugerentes de neumopatia por CoVID 19.